Hallazgos: Tráquea y bronquios principales permeables. Traqueocele en segmento proximal de tráquea torácica. Grandes vasos mediastínicos de trayecto y calibre normales. Aorta con calcificaciones parietales. No se observan linfonodos mediastínicos ni hiliares aumentados de tamaño. Tres nódulos localizados en el segmento lateral del lóbulo medio de hasta 4 mm, sin cambios. Persisten nódulos en el segmento posterior del lóbulo superior derecho y en la língula, sin cambios. En el segmento superior del lóbulo inferior izquierdo se observa un quiste de 8 mm. Algunos nódulos subpleurales de hasta 5 mm, sin variaciones No se observa derrame pleural. Corazón de tamaño normal. Cambios degenerativos en columna torácica. Litiasis renal izquierda de 3 mm, no obstructiva.
Impresión: Pequeños nódulos pulmonares bilaterales, de naturaleza indeterminada, sin cambios respecto a examen de Noviembre de 2008. Litiasis renal izquierda.